Hallazgos: Tráquea y bronquios principales permeables, de calibre normal. Parénquima pulmonar de estructura normal sin focos de condensación ni nódulos pulmonares mayores de 3 mm. Discreto derrame pleural bilateral con atelectasia pasiva asociada. La aorta ascendente mide 28 mm en la descendente 22 mm. El tronco de la arteria pulmonar mide 24 mm. Arteria subclavia derecha aberrante como variante. Corazón de tamaño conservado. Leve cantidad de líquido percárdico. Linfonodos mediastínicos, hiliares y parietales sin alteraciones.
Impresión diagnóstica: Discreto derrame pleural.